TC de tórax

Hallazgos:
Vía aérea principal permeable, con secreciones en el lumen de la tráquea. Pequeño traqueocele posterolateral derecho. No se observa focos de condensación ni nódulos sospechosos. Bandas atelectásicas bibasales. Grandes vasos mediastínicos permeables y de calibre conservado. No se observa derrame pleural. Corazón de tamaño normal. Linfonodos mediastínicos normales. No se observa lesiones óseas destructivas o traumáticas.

Impresión diagnóstica:
Sin hallazgos de significado patológico.